TC de tórax

Hallazgos:
Árbol tráqueo-bronquial principal permeable. Tubo traqueal situado a 29 mm de la carina. Focos de condensación y atelectasia que comprometen casi totalmente los lóbulos inferiores. Nódulo pulmonar de 6 mm en segmento anterior del lóbulo superior derecho. No se observa derrame pleural. No se observa linfonodos mediastínicos mayores de 10 mm. Corazón de tamaño normal. Grandes vasos mediastínicos de trayecto y calibre normales. Aumento de la densidad del tejido adiposo mediastínico y cervical inferior, sin evidencia de colecciones líquidas ni neumomediastino. Aumento de densidad del plano celular subcutáneo de la pared anterosuperior del tórax. Catéter venoso central subclavio izquierdo con extremo en tronco venoso braquiocefálico ipsilateral. Sonda esofágica, con extremo en estómago. Nódulo suprarrenal izquierdo de baja densidad que mide 28 mm.

Impresión:
Condensación y atelectasia de los lóbulos inferiores. Signos de edema del tejido adiposo mediastínico superior, cervical y subcutáneo cervicotorácico. Nódulo pulmonar derecho de naturaleza indeterminada. Nódulo suprarrenal izquierdo.